Informe de TC de tórax
Hallazgos: Vía aérea principal permeable. No se observa focos de condensación ni nódulos pulmonares sospechosos. No se observa derrame pleural. Grandes vasos mediastínicos de calibre conservado. Corazón de tamaño normal. No se observa derrame pericárdico. No se identifica adenopatías mediastínicas, hiliares ni axilares. Nódulo hipodenso tiroideo derecho de 13 mm. Esqueleto torácico sin lesiones destructivas.
Impresión: Nódulo tiroideo derecho. Resto del examen sin hallazgos significativos.